Informe de TC de tórax
Hallazgos: Examen técnicamente adecuado, con buena opacificación de la arteria pulmonar y sus ramas. No se observa defectos de llene en el árbol arterial pulmonar compatibles con trombos. Tronco de la arteria pulmonar de 30 mm de diámetro con una relación Ao/AP > 1. Cámaras cardiacas de tamaño conservado, con relación VD/VI < 1. Ateromatosis cálcica coronaria y calcificación del anillo mitral. Ateromatosis cálcica aórtica. Leve dilatación de la aorta ascendente, mide 40 mm. No se observa linfonodos mediastínicos aumentados de tamaño. Superficies pleurales y pericardio sin alteraciones. Árbol traqueo-bronquial principal permeable. Discreto engrosamiento bronquial difuso. Pulmones sin imágenes de condensación ni nódulos sospechosos. Algunos nódulos calcificados, sin significado patológico en el lóbulo inferior izquierdo. Atelectasias subsegmentarias bibasales. Fusión de los arcos posteriores de la quinta y sexta costillas derechas.
Impresión: Examen sin evidencias de tromboembolismo pulmonar. Atelectasias subsegmentarias bibasales. Ateromatosis cálcica aortocoronaria. Leve dilatación de aorta ascendente.